Hallazgos: Árbol traqueo-bronquial principal permeable. Pulmones adecuadamente insuflados, sin imágenes de condensación. No se observa nódulos pulmonares mayores de 3 mm de diámetro. Atelectasia subsegmentaria en el segmento apical del LSD. No se observa derrame pleural. Corazón de tamaño normal. No se observa derrame pericárdico. Grandes vasos mediastínicos de trayecto y calibre normales. Linfonodos mediastínicos e hiliares de tamaño conservado. Esqueleto torácico sin alteraciones significativas.
Impresión diagnóstica: Sin hallazgos patológicos significativos.